TC DE TÓRAX

DESCRIPCIÓN DE HALLAZGOS:
Tráquea y bronquios principales de calibre normal, permeables. Leve engrosamiento de las paredes bronquiales. Leve enfisema paraseptal y trazas de enfisema centrolobulillar. Discreto retículo subpleural en el pulmón derecho. Nódulo solido de 4mm en segmento basal posterior del LID. Nódulos sólidos subpleurales de 3mm en del LSI. Pequeña opacidad peribronquiolar en el segmento apicoposterior del lóbulo superior izquierdo, inespecífica. No se identifica áreas de condensación. No hay evidencias de derrame pleural. Corazón de tamaño normal. Calcificaciones en arterias coronarias. Arteria pulmonar de calibre normal. Aorta de calibre conservado. No se observa adenopatías mediastínicas. Pequeña hernia de Bochdalek bilateral, con contenido adiposo. No se identifica lesiones óseas. Nódulo suprarrenal izquierdo de 22 mm, con densidad de 10 UH, que probablemente corresponda a adenoma.

IMPRESIÓN DIAGNÓSTICA:
Pequeño nódulo pulmonar basal derecho, de naturaleza indeterminada. Mínimo enfisema pulmonar. Retículo periférico pulmonar derecho, inespecífico, pudiera traducir enfermedad pulmonar difusa inicial. Ateromatosis cálcica coronaria.